Informe de TC de tórax
Descripción de hallazgos: Vía aérea principal permeable. No se observa focos de condensación ni nódulos pulmonares mayores de 5 mm. Superficie pleural lisa, sin derrame. Grandes vasos mediastínicos permeables y de calibre conservado. Arteria subclavia derecha aberrante, como variante anatómica. Corazón de tamaño normal, no se observa derrame pericárdico. No se identifica adenopatías hiliares o mediastínicas. En la región paravertebral izquierda, adyacente al cuerpo vertebral T3, se observa una lesión nodular bien delimitada, homogénea, con densidad líquido, de 19 mm en su diámetro mayor, sin alteraciones de las estructuras óseas adyacentes ni del tejido circundante. Otra imagen similar más pequeña adyacente a la lesión principal en el tejido adiposo extrapleural. Nódulo hipodenso tiroideo izquierdo de 9 mm. Esqueleto torácico sin lesiones de aspecto agresivo.
Impresión: Lesión quística mediastínica posterior izquierda, que puede ser de origen neural. Pequeño nódulo tiroideo izquierdo.